Hallazgos: Árbol traqueo-bronquial principal permeable. Pulmones adecuadamente insuflados, sin imágenes de condensación ni nódulos mayores de 4 mm. Superficies pleurales y pericardio sin alteraciones. Corazón de tamaño normal. Grandes vasos mediastínicos de trayecto y calibre normales. En tercio superior del esófago torácico, a la altura de los cuerpos vertebrales D2 y D3, se identifica imagen lineal densa de morfología triangular, de densidad cálcica, que mide 11 x 1 x 23 mm de eje anteroposterior, transverso y longitudinal respectivamente, incrustado en las paredes esofágicas, las que se encuentran engrosadas y de aspecto edematoso. Se asocia a aumento de atenuación del tejido adiposo periesofágico. No se observan colecciones mediastínicas ni gas extraluminal. No se observan linfonodos mediastínicos aumentados de tamaño. Esqueleto torácico sin lesiones traumáticas ni infiltrativas evidentes.
Impresión: Cuerpo extraño esofágico, con cambios inflamatorios parietales esofagicos, sin signos de perforación ni colecciones..